Hallazgos:
Árbol tráqueo-bronquial principal permeable. Grandes vasos mediastínicos de trayecto y calibre normal. Calcificaciones parietales de la aorta y origen de subclavia izquierda. En el segmento apicoposterior del lobulo superior izquierdo se observa dos nodulos de contorno lobulado, de aproximadamente 12 mm de diámetro adyacentes a los ejes broncovasculares. Hacia el núcleo de este lóbulo se observa al menos otros tres nodulos adyacentes a los vasos, el mayor de aproximadamente 12 mm. Adenopatías hiliares izquierdas de hasta 13 mm en el eje menor. Adenopatías mediastínicas aortopulmonares, precarinales y paratraqueales derechas. La aortopulmonar mide 13 mm, la precarinal mide 22 mm y la paratraqueal mide 23 mm. Corazón de tamaño normal.

Impresión:
Nódulos pulmonares izquierdos y adenopatías hiliares y mediastínicas compatibles con enfermedad metastásica.